TOMOGRAFÍA COMPUTADA DE TÓRAX
ANTECEDENTES CLÍNICOS: Ex tabáquica, control nódulo pulmonar. Se compara con tomografías previas, última de agosto de 2017.
HALLAZGOS: Vía aérea principal permeable. No se observa focos de condensación. Nódulo de 2 mm en el lóbulo superior derecho, sin cambios (imagen 90), posiblemente corresponda a impactación mucosa. Opacidad pulmonar focal en la región medial del segmento basal posterior del lóbulo inferior derecho, de discreto mayor tamaño que en examen previo, sin componente sólido definido. No se observa derrame pleural. Grandes vasos del mediastino permeables y de calibre normal. Escasas placas de ateroma parcialmente calcificadas parietales aórticas. Corazón de tamaño normal. No se observa derrame pericárdico. Linfonodos mediastínicos de tamaño normal. Aumento difuso de tamaño de la glándula tiroides, con un nódulo en el istmo de aproximadamente 14 mm y otro más pequeño en el lóbulo izquierdo. Pequeña hernia hiatal por deslizamiento. No se observa lesiones óseas destructivas.
IMPRESIÓN: Opacidad pulmonar focal fibrosante basal derecha, de discreto mayor tamaño y pequeño nódulo pulmonar de lóbulo superior derecho, sin cambios. Ateromatosis aórtica. Pequeña hernia hiatal. Bocio nodular.